Tomografía computada de tórax
Hallazgos: Examen técnicamente adecuado, con buena opacificación de la arteria pulmonar y sus ramas. No se observa defectos de llene en el árbol arterial pulmonar compatibles con trombos. El tronco de la arteria pulmonar mide 28 mm de diámetro. Cámaras cardiacas de tamaño conservado, con relación VD/VI < 1. Elongación de vasos supraaórticos, el resto de los grandes vasos mediastínicos de trayecto y calibre habitual. Ateromatosis cálcica leve en la aorta descendente. Catéter venoso subclavio derecho con extremo distal en vena cava superior. Adenopatías paratraqueales superiores e inferiores derechas, subcarinales e hiliares derechas, de hasta 15 mm, de similar tamaño. Superficies pleurales y pericardio sin alteraciones. Árbol traqueo-bronquial principal permeable. Disminución leve de extensión y significativa de la densidad del compromiso parenquimatoso pulmonar global, tanto de las áreas de vidrio esmerilado y las grandes condensaciones, con persistencia de focos de condensación perobroncovasculares y periféricos que actualmente se asocian a bronquielectasias cilíndricas y leve retracción de las cisuras, determinando distorsión de la arquitectura pulmonar. Dilatación esofágica, sin cambios. Esqueleto torácico sin lesiones de aspecto agresivo.
Impresión diagnóstica: Examen sin evidencia de tromboembolismo pulmonar. Similar extensión y moderada regresión de la densidad del compromiso parenquimatoso pulmonar, con persistencia de focos de condensación con características de neumonía en organización. Resto del estudio sin cambios significativos.